Informe de TC de tórax
Hallazgos: Árbol tráqueo-bronquial principal permeable. Pulmones bien insuflados. Discreto engrosamiento del intesticio axial más acentuado en las bases, con pequeños focos de opacidades en vidrio esmerilado en las bases. Atelectasias subsegmentarias bibasales con retracciones pleurales focales. Escasas imágenes de enfisema centrolobulillar . No se identifican imágenes de condensación o nódulos pulmonares mayores de 3mm. Derrame pleural izquierdo de escasa cuantía. No se observa linfonodos mediastínicos aumentados de tamaño. Grandes vasos mediastínicos de trayecto normal.Tronco de la arteria pulmonar mide 34 mm, menor que en examen previo. Placas de ateroma calcificadas en arco aórtico, arterias coronarias y en el origen de ramas supraaórticas. Corazón aumentado de tamaño. Pericardio sin alteraciones. Cambios degenerativos de la articulacion glenohumeral sin cambios. Lesión de aspecto mixto del cuerpo y de los elementos posteriores de la novena vertebral dorsal.
Impresión: Las imágenes pulmonares pueden corresponder a algún grado de congestión pulmonar (menor que en examen de mayo de 2013) Cardiomegalia. Moderada dilatacion del tronco de la arteria pulmonar. Ateroesclerosis de aorta y coronarias.